INFORME DE TC DE TÓRAX

HALLAZGOS:
Examen técnicamente limitado por adquisición en espiración y artefacto de movimiento respiratorio. Opacificación adecuada de arteria pulmonar y sus ramas. No se observa defectos de llenado sugerentes de trombos. Tronco de la arteria pulmonar de calibre normal, mide 28 mm. Aorta de calibre normal, permeable. Calcificación en el origen del tronco arterial braquiocefálico derecho y en la pared de la aorta descendente. Dilatación de cámaras cardíacas derechas y de la aurícula izquierda. No se observa derrame pericárdico. Derrame pleural derecho masivo, con densidad líquida, sin signos de loculación, que determina atelectasia completa del lóbulo inferior y parcial de lóbulos superior y medio. No se observa engrosamiento de las hojas pleurales. Derrame pleural laminar izquierdo. Tráquea y bronquios principales permeables. Focos de condensación peribroncovasculares en todo el pulmón izquierdo. Linfonodos mediastínicos de tamaño normal. No se identifican lesiones de aspecto agresivo en el esqueleto torácico. Engrosamiento del plano dermo-epidérmico de la mama derecha, nódulos calcificados en el espesor del tejido mamario derecho. Signos de edema del tejido adiposo subcutáneo de la pared toracoabdominal.

IMPRESIÓN:
Sin evidencias de tromboembolismo pulmonar. Neumonía multifocal extensa izquierda. Derrame pleural derecho masivo. Dilatación de cámaras cardíacas derechas y de aurícula izquierda. Ateromatosis aórtica.